TOMOGRAFÍA COMPUTADA DE TÓRAX
HALLAZGOS: Árbol tráqueo-bronquial principal permeable. Grandes vasos mediastínicos de trayecto y calibre normal. Nódulo de 3mm, calcificado , en segmento lingular superior. Densidad plana de aspecto cicatricial en el vértice del lobulo superior derecho, sin cambios. Disminución de volumen del lobulo superior izquierdo, con algunas densidades lineales de aspecto residual y discretas bronquiectasias cilíndricas. Adenopatías mediastinicas subcarinales, mide 15 mm en el eje menor (media 9 mm). Adenopatía paratraqueal izquierda, mide 12 mm en el eje menor (media 8 mm). Adenopatía paratraqueal inferior derecha sin cambios, mide 16 mm en el eje menor. Adenopatías hiliares derechas de 8 y 12 mm de diámetro (no perceptibles en control previo). Corazón de tamaño normal. Quistes hepáticos simples.
IMPRESIÓN: Adenopatías mediastínicas subcarinal y paratraqueal inferior. Adenopatías hiliares a derecha. Nódulo pulmonar calcificado de aspecto benigno en pulmon izquierdo.